TC de tórax

Hallazgos:
Examen técnicamente adecuado, con buena opacificación de la arteria pulmonar y sus ramas. No se observan defectos de llene en el árbol arterial pulmonar que sugieran trombos. Tronco de la arteria pulmonar de 30 mm de diámetro. Cámaras cardiacas de tamaño conservado, con relación VD/VI < 1. Grandes vasos mediastínicos sin alteraciones. Linfonodos mediastínicos subcarinales aumentados de tamaño en rango no patológico, probablemente reactivos. Pericardio sin alteraciones. Árbol traqueo-bronquial principal permeable, con algunas secreciones. Persisten las múltiples cavitaciones visualizadas en estudio previo, particularmente las del segmento anterior del lóbulo superior derecho. Ya no se observa los focos parchados en vidrio esmerilado. Los nódulos centrolobulillares han remitido parcialmente. Persiste la atelectasia-condensación de gran parte del lóbulo inferior derecho.

Impresión diagnóstica:
Examen sin evidencias de tromboembolismo pulmonar. Estabilidad de las cavitaciones y de la atelectasia-condensación inferior derecha, con remisión completa de los focos parchados en vidrio esmerilado y parcial de las opacidades centrolobulillares.